TOMOGRAFÍA COMPUTADA DE TÓRAX
HALLAZGOS: Árbol traqueo bronquial principal permeable. Los numerosos nódulos pulmonares no presentan variaciones. El mayor de ellos se ubica en el segmento anterior del LSD y mide 15 mm. La mayoría de ellos en "vidrio esmerilado". No se observa derrame pleural. No se observa linfonodos mediastínicos aumentados de tamaño. Aorta y arteria pulmonar de calibre normal. Silueta cardíaca de tamaño normal. Nódulos mamarios sin variaciones. Aumento de tamaño de la glándula tiroides, con varios nódulos hipodensos
IMPRESIÓN DIAGNÓSTICA: Nódulos pulmonares estables en tamaño. Bocio multinodular y nódulos mamarios sin variaciones.